Tomografía computada de tórax

Hallazgos:
Examen limitado técnicamente por artefacto de movimiento. Se logró adecuada opacificación de la arteria pulmonar y sus ramas.No se observa defectos de llene en el árbol arterial pulmonar compatibles con trombos. Tronco de la arteria pulmonar de 24 mm de diámetro. Cámaras cardiacas de tamaño conservado, con relación VD/VI < 1. Grandes vasos mediastínicos de disposicion normal.Catéter de reservorio pectoral izquierdo con via venosa que presenta su extremo distal insinuado en vena cava superior. Árbol traqueo-bronquial principal permeable. Engrosamiento septal hacia ambos ápices y peribroncovascular. Focos de condensación en el segmento apical del LSD y ápicoposterior del LSI. Moderado derrame pleural bilateral, con densidad de agua, sin signos de loculación, no evidente en examen previo, con atelectasia pasiva del parénquima pulmonar subyacente. Adenopatías paraaórticas, subaórticas, hiliares izquierdas y cervicales sin cambios. Lesiones escleróticas en los arcos costales anteriores de la sexta, séptima y octava costilla izquierda y octava costilla derecha y en cuerpos vertebrales de T1 a T12, sin cambios.

Impresión diagnóstica:
Examen sin evidencias de tromboembolismo pulmonar. Engrosamiento del intersticio axial y periférico, inespecifico, podria corresponder a edema pulmonar. Focos de condensación en ambos lóbulos superiores. Moderado derrame pleural bilateral. Adenopatías mediastínicas, hiliares izquierdas y cervicales inferiores, sin cambios. Lesiones óseas escleróticas, que sugerentes de implantes secundarios, sin cambios.